INFORME DE TC DE TÓRAX
HALLAZGOS: Arbol traqueo-bronquial permeable. No se observa imágenes de condensación, ni nódulos sospechosos. No se observa derrame pleural ni pericárdico. Corazón de tamaño normal. Grandes vasos de calibre y trayecto normal. No se observa linfonodos mediastínicos aumentados de tamaño. Esqueleto torácico sin lesiones traumáticas ni destructivas.
IMPRESIÓN: Examen sin hallazgos de diseminación torácica.